Tomografía computada de tórax
Descripción de hallazgos: Artefacto de movimiento lo que limita la interpretación de la imagen. Árbol traqueo-bronquial principal permeable. Pequeño traqueocele posterolateral derecho. Pulmones adecuadamente insuflados, sin imágenes de condensación ni nódulos pulmonares sospechosos mayores de 6 mm. Superficies pleurales y pericardio sin alteraciones. Corazón de tamaño normal. Grandes vasos mediastínicos de trayecto y calibre normales. No se observan linfonodos mediastínicos aumentados de tamaño. Esqueleto torácico sin lesiones traumáticas ni infiltrativas evidentes.
Impresión: Examen sin hallazgos patológicos.